Tomografía computada de tórax

Descripción de hallazgos:
Árbol tráqueo-bronquial principal permeable. Grandes vasos mediastínicos de trayecto y calibre normal. Ateromatosis a placas no calcificadas del arco y aorta descendente. Pulmones moderadamente insuflados, sin imágenes de condensación ni nódulos. Pequeña atelectasia lineal basal posterior derecha. No se observa derrame pleural. No se observa linfonodos mediastínicos aumentados de tamaño. Corazón de tamaño normal.

Impresión:
Estudio sin signos de diseminación intratorácica. Pequeña atelectasia lineal basal posterior derecha.